Hallazgos: Árbol tráqueo-bronquial principal permeable. Grandes vasos mediastínicos de trayecto y calibre normal. Pulmones bien insuflados, sin imágenes de condensación. Nódulo de 6,5 mm. En el segmento lateral del lóbulo medio. Nodulo de 6 mm basal lateral del LID. Nodulo de 3 mm. Posterior del LSD. Nodulo paracisural menor, de 2 mm. No se observa derrame pleural. No se observa linfonodos mediastínicos aumentados de tamaño. Corazón de tamaño normal.
Impresión: Nódulos pulmonares derechos, de naturaleza indeterminada.